Tomografía computada de tórax

Hallazgos:
Examen técnicamente adecuado, con buena opacificación de la arteria pulmonar y sus ramas. No se observan defectos de llene en el árbol arterial pulmonar compatibles con trombos. Tronco de la arteria pulmonar de 27 mm de diámetro. Cámaras cardiacas de tamaño conservado, con relación VD/VI < 1. Se aprecia circulación colateral en mediastino y pared torácica izquierda. Resto de los grandes vasos mediastínicos sin alteraciones. No se observan linfonodos mediastínicos aumentados de tamaño. Pericardio sin alteraciones. No se aprecia derrame pleural. Árbol traqueo-bronquial principal permeable. Atelectasias bibasales subsegmentarias. Signos de relleno alveolar periférico apical derecho. Dos nódulos subpleurales de hasta 4 mm en el segmento superior del LID. Signos de mastectomía derecha. Esqueleto torácico sin lesiones.

Impresión:
Examen sin evidencias de tromboembolismo pulmonar. Signos de relleno alveolar apical derecho, que puede estar en el contexto de cuadro inflamatorio-infeccioso. El resto de las alteraciones fueron descritas en los hallazgos.